TC de tórax
Hallazgos: Tráquea y bronquios principales permeables. En el parénquima pulmonar se advierte disminución de volumen y distorsión por retracción de los aspectos mediales en el lóbulo superior y medio derechos, compatible con cambios postradioterapia. Atelectasia pasiva de segmentos basales del lóbulo inferior izquierdo secundaria a elevación de este hemidiafragma, de menor cuantía que en el estudio previo. No se observa derrame pleural. Hay un nódulo no calcificado de 5 mm en el plano cisural mayor derecho, que ya estaba presente en el estudio previo y no ha variado significativamente. La arteria pulmonar y la aorta son de calibre normal, permeables. Las cámaras cardiacas son de tamaño conservado. No observo masas ni adenopatías mediastínicas.
Impresión: Sin evidencias de recidiva en su enfermedad de base a nivel intratorácico. Pequeño nódulo pulmonar derecho, estable. Parálisis diafragmática izquierda, con discreta mayor insuflación pulmonar que en estudio previo.